Informe de TC de tórax

Descripción de hallazgos:
Árbol traqueo-bronquial principal permeable. Pulmones adecuadamente insuflados, no observo focos de condensación. El parénquima presenta patrón en mosaico biapical, asociado a línea parenquimatosas de aspecto residual. Algunos nódulos pulmonares en ambos campos pulmonares, el mayor de 3 mm en el segmento basal lateral del LII (imagen 89), de aspecto inespecífico. No observo derrame pleural ni engrosamientos pleurales o pericárdicos. Corazón de tamaño normal. Grandes vasos mediastínicos de trayecto y calibre normales. No se observan linfonodos mediastínicos aumentados de tamaño. Lesiones oseas mixtas de aspecto agresivo en los arcos costales izquierdo 4° 5°, y 6° con componente de partes blandas asociado, compatibles con focos secundarios. Lesiones osteoblásticas en múltiples cuerpos vertebrales, uno de ellos (T12) infiltrado completamente y con colapso óseo asociado, compatibles con compromiso secundario.

Impresión diagnóstica:
Múltiples lesiones líticas y blásticas en cuerpos vertebrales y arcos costales, compatibles con localizaciones secundarias. Nódulos pulmonares bilaterales de hasta 3 mm, de aspecto inespecífico.